Tomografía computada de tórax

Descripción de hallazgos:
Examen técnicamente adecuado, con buena opacificación de la arteria pulmonar y sus ramas. No se observan defectos de llene en la arteria pulmonar y sus ramas compatibles con trombos. Tronco de la arteria pulmonar de 23 mm de diámetro. Corazón de tamaño conservado, con relación VD/VI < 1. Pericardio sin alteraciones. Grandes vasos mediastínicos sin alteraciones. No se observan linfonodos mediastínicos aumentados de tamaño. No se observa derrame pleural ni neumotórax. Tráquea y bronquios principales permeables. Pulmones adecuadamente insuflados, sin imágenes de condensación ni nódulos mayores de 5 mm. Esqueleto torácico sin lesiones traumáticas ni destructivas evidenteS.

Impresión diagnóstica:
Examen sin evidencia de tromboembolismo pulmonar.